TC DE TÓRAX

HALLAZGOS:
Árbol traqueo-bronquial principal permeable. Bandas atelectásicas basales bilaterales mayor a derecha. Nódulo pulmonar en el segmento basal anteromedial del lóbulo inferior izquierdo de 7 mm. Leve enfisema centrolobulillar en el lóbulo inferior izquierdo. Superficies pleurales y pericardio sin alteraciones. Corazón de tamaño normal. Grandes vasos mediastínicos de trayecto y calibre normales. Ateromatosis aórtica y de arterias coronarias. Imagen nodular hipodensa bien delimitada de 10 mm de diámetro menor en mediastino anterior. Nódulo tiroideo derecho de 38 mm. En imágenes de abdomen superior se observa dilatación de la vía biliar intra y extrahepática y posibles quistes renales bilaterales. Esqueleto torácico sin lesiones traumáticas ni infiltrativas evidentes.

IMPRESIÓN:
Nódulo pulmonar izquierdo de naturaleza indeterminada. Lesión ovalada mediastino anterior, pudiera corresponder a una lesión de origen tímico. Ateromatosis aórtica y de arterias coronarias. Nódulo tiroideo derecho.